Tomografía computada de tórax
Hallazgos: Tráquea y bronquios principales permeables. Se observa significativo ascenso del hemi diafragma izquierdo. Atelectasia de la língula y gran parte del lóbulo inferior izquierdo en sus segmentos basales, bronquios respectivos permeables. Nódulo poligonal de 5 mm en el segmento anterior del lóbulo superior derecho. No se observan nódulos pulmonares de aspecto sospechoso. Extenso enfisema centro lobulillar de predominio apical bilateral. Corazón de tamaño normal. La aorta ascendente mide 30 mm y el tronco de la arteria pulmonar mide 42 mm. Se observa calcificación de los velos valvulares aórticos. Placas de ateroma calcificada a nivel aorta ascendente, arco aórtico, aorta descendente y origen de troncos supra aórticos. Adenopatía mediastínica para traqueal inferior derecha de 16 mm., aumento del número de linfonodos mediastínicos. Esqueleto óseo torácico sin lesiones destructivas.
Impresión: Atelectasia de la língula y del lóbulo inferior izquierdo. Extenso enfisema centro lobulillar de predominio apical. Signos de hipertensión pulmonar. Adenopatía para traqueal inferior derecha. Ateromatosis cálcica aórtica.